Hallazgos: Vía aérea principal permeable. No se observan focos de condensación. Nódulos pulmonares espiculados bilaterales, que no muestran cambios significativos respecto a examen previo. No se observa derrame pleural ni neumotórax. Superficie pleural sin alteraciones. Grandes vasos mediastínicos de trayecto y calibre conservados, con algunas placas de ateroma calcificadas parietales aórticas. Corazón de tamaño conservado. No se observan linfonodos mediastínicos aumentados de tamaño. Engrosamiento nodular parietal en tercio medio de esófago sin cambios. Reservorio de quimioterapia de pared torácica izquierda con catéter en extremo en vena cava superior. Signos de mastectomía derecha, con algunas calcificaciones en la pared. No se observan lesiones óseas.
Impresión diagnóstica: Nódulos pulmonares bilaterales sin cambios con respecto a examen previo. Engrosamiento nodular esofágico sin cambios. Ateromatosis aórtica.